HALLAZGOS: Vía aérea principal permeable. Engrosamiento leve de las paredes bronquiales. Secreciones en el bronquio fuente izquierdo. Retículo subpleural bilateral con leve predominio en las bases, asociado a osificaciones dendritiformes y algunas bronquiolectasias por tracción basales. No se observa panal. No se observa focos de condensación. Opacidad nodular focal sólida de 10 mm en la língula. Pequeña cisura accesoria la língula. Superficies pleurales sin alteraciones. Corazón de tamaño normal. Pericardio sin alteraciones. Placas de ateroma parcialmente calcificadas en coronarias, aorta y troncos supraaórticos. Grandes vasos mediastínicos de trayecto y calibre conservado. No se observa adenopatías mediastínicas. Esqueleto torácico sin lesiones traumáticas ni destructivas. Espondilosis dorsal. Hígado de bordes romos, con mayor volumen del lóbulo izquierdo, como signo de daño hepático crónico.
IMPRESIÓN: Examen sin signos de diseminación intratorácica de su primario conocido. Enfermedad pulmonar intersticial difusa con algunos elementos de fibrosis, con patrón de probable UIP. Opacidad nodular focal en la língula, de naturaleza indeterminada. Ateromatosis aortocoronaria y de troncos supraaórticos.